Informe de TC de tórax

Hallazgos:
Tráquea y bronquios principales permeables. No se observan imágenes de condensación ni nódulos sospechosos. Superficies pleurales y pericardio sin alteraciones. Corazón de tamaño normal. Grandes vasos mediastínicos de calibre y trayecto normales. No se identifican adenopatías mediastínicas. Se observan algunos linfonodos cervicales de tamaño normal. Esqueleto torácico sin lesiones traumáticas ni destructivas. Tejido tímico en mediastino anterior.

Impresión:
Examen sin hallazgos patológicos significativos.